TC DE TÓRAX

HALLAZGOS:
Examen técnicamente adecuado, con buena opacificación de la arteria pulmonar y sus ramas. No se observa defectos de llene en el árbol arterial pulmonar compatibles con trombos. Tronco de la arteria pulmonar de 23 mm de diámetro, normal. Cámaras cardiacas de tamaño conservado, con relación VD/VI < 1. Aorta y vasos supra-aorticos de calibre y trayecto normales. Focos de condensación multifocales bilaterales de distribución periobroncovascular y periférica, que respetan las cisuras. Adenopatías mediastínicas paratraqueales inferiores derechas, subaorticas, subcarinales de hasta 13 mm. Adenopatías hiliares bilaterales de hasta 15 mm a derecha. Superficies pleurales y pericardio sin alteraciones. No se observa derrame pleural. Árbol traqueo-bronquial principal permeable. No se observa nódulos sospechosos. Esqueleto torácico sin lesiones traumáticas ni infiltrativas evidentes.

IMPRESIÓN:
Examen sin evidencias de tromboembolismo pulmonar. Focos de condensación multifocales bilaterales ¿neumonia bacteriana? ¿neumonia organizada criptogénica? Adenopatías mediastínicas e hiliares, de aspecto reactivo.